TC DE TÓRAX

HALLAZGOS:
Tráquea y bronquios principales permeables. Impactaciones mucosas en algunos bronquios distales bilaterales, especialmente en lóbulos inferiores. Focos de relleno alveolar y vidrio esmerilado de distribución peribroncovascular, en lóbulo inferior derecho y de menor cuantía en los segmentos basal anteromedial del lóbulo inferior izquierdo y lingular inferior. Nódulo pulmonar sólido de 8 mm en el segmento basal lateral del lóbulo inferior derecho. También se observa algunos nódulos pulmonares calcificados, benignos. Opacidades pleuroparenquimatosas apicales bilaterales, a derecha con calcificaciones, de aspecto cicatricial. Tenue retículo subpleural en los lóbulos inferiores. Corazón de tamaño normal. Calcificaciones en vasos coronarios. Grandes vasos mediastínicos de calibre y trayecto conservados. Placas calcificadas en aorta y vasos supraaórticos. No se observa derrame pleural. Pericardio sin alteraciones. No se observa linfonodos mediastínicos mayores de 10 mm. Linfonodos subcarinales calcificados. Esqueleto torácico sin lesiones infiltrativas evidentes. Cambios degenerativos en columna dorsal y acuñamiento de cuerpo vertebral L2, con erosión de la plataforma superior, de aspecto degenerativo. Leve disminución de altura anterior del cuerpo vertebral T12.

IMPRESIÓN DIAGNÓSTICA:
Focos de relleno alveolar bilaterales, de aspecto infeccioso - inflamatorio. Nódulo pulmonar en segmento basal posterior del lóbulo inferior derecho, de naturaleza indeterminada. Ateromatosis aortocoronaria. Acuñamiento de L2.